TC DE TÓRAX
DESCRIPCIÓN DE HALLAZGOS: Aorta torácica de calibre y trayecto conservados en todos sus segmentos. Las arterias subclavias se encuentran de calibre conservado. Discreto engrosamiento concentrico residual de la pared de un segmento de aorta descendente. Tronco de la arteria pulmonar de calibre normal. Corazón de tamaño normal. Sin derrame pericárdico. Tráquea y bronquios fuentes permeables. Pulmones adecuadamente insuflados, sin imágenes de condensación, nódulos ni derrame pleural. No se observa linfonodos mediastínicos mayores de 10 mm. Esqueleto torácico sin lesiones destructivas. Espondilosis de columna vertebral dorsal. Nódulos hipodensos en el lóbulo tiroideo derecho menores de 1 cm.
IMPRESIÓN: Control aortitis, estable con respecto a exámenes previos. Bocio multinodular.